Tomografía computada de tórax
Antecedentes clínicos: CA pulmonar etapa IV. Obs neumonía necrotizante.
Hallazgos: Enfisema pulmonar. Persiste la masa hiliar derecha de aspecto adenopático y neoplásico con oclusión del bronquio para el lóbulo medio. Este último lóbulo se observa casi completamente atelectásico, con broncograma mucoso en su interior. Persiste también la lesión pulmonar basal derecha, de amplia base pleural, heterogénea con uso de contraste, con una pequeña excavación y signos de sugerentes de invasión del tejido adiposo extrapleural, de similar tamaño en los controles, y que
Impresión diagnóstica: No se observa derrame pleural. No se observan otros focos de condensación. Persisten los trombos en el lóbulo inferior derecho, tenuemente visibles en este estudio. Aorta torácica y arteria pulmonar sin cambios. Aterosclerosis aórtica y coronaria. Corazón de tamaño normal. Adenopatías mediastínicas también sin variaciones. Metástasis óseas.